TOMOGRAFÍA COMPUTADA DE TÓRAX

HALLAZGOS:
Árbol traqueobronquial principal permeable. No se observan nódulos sospechosos ni imágenes de condensación. Pequeños focos de engrosamiento pleural bilaterales, principalmente a derecha, inespecíficos. No se observa derrame pleural. Grandes vasos mediastínicos de calibre y trayecto normales. Corazón de tamaño normal. No se observan linfonodos mediastínicos aumentados de tamaño. Esqueleto torácico sin evidencia de lesiones . Leve aumento difuso de tamaño de la glándula tiroides. Incidentalmente se observa dilatación de la vía biliar intra hepática, adenopatías en el hilio hepático y ligamento gastrohepático, asociadas a leve ascitis. Quistes parapiélicos bilaterales mayor a derecha, en donde se observan múltipes cálculos de hasta 6 mm en posición declive en su interior.

IMPRESIÓN:
Examen sin evidencia de diseminación de primario conocido.